Informe de TC de tórax
Antecedentes clínicos de NIH. Tos y expectoración. Cirrosis hepática. Se dispone de tomografía computada previa del 20 de agosto del 2018 para comparar. Hallazgos. Persisten focos parcheados de patrón en vidrio esmerilado pulmonar bilateral perihiliar. Leve menor compromiso del vidrio esmerilado la actualidad . Se han agregado algunos focos condensantes nodulares en segmentos del lóbulo inferior derecho de hasta 13 mm. Engrosamiento de septos interlobulillares bilateral, de contorno liso y bien definido. Se ha retirado tubo endotraqueal. Sonda del interior del esófago no visible en estudio previo. Derrame pleural bilateral, de hasta 4. 3 cm a izquierda, el que mide previamente 3.5 cm. Atelectasia en lóbulo inferior izquierdo adyacente. Corazón con aumento de tamaño del VI. Arteria pulmonar de 26 mm. Aorta calibre y trayecto normales. No se han agregado adenopatías mediastínicas ni axilares categóricas. Múltiples linfonodos no mayor de de 6 mm en mediastino y en grupo retrocrural, de leve mayor tamaño respecto del estudio previo, probablemente reactivos. Catéter epicutáneo derecho con extremo distal en vena cava superior, sin cambios. Fracturas por insuficiencia de algunos cuerpos vertebrales dorsales sin colapso del cuerpo vertebral. No evidencian cambios. Resto sin variación.
Impresión: Persistencia del compromiso pulmonar con atenuación en vidrio esmerilado, similar al estudio anterior y aparición de pequeño foco condensante en el lóbulo inferior derecho. Signos de edema intersticial. Derrame pleural bilateral, de similar cuantía que en estudio previo.